Tomografía computada de tórax
Descripción de hallazgos: Árbol traqueo-bronquial principal permeable. No se observa focos de condensación ni nódulos sospechosos. Superficies pleurales y pericardio sin alteraciones. Corazón de tamaño normal. Grandes vasos mediastínicos permeables, de calibre y trayecto conservados. No se observan adenopatías mediastínicas ni hiliares. Linfonodo axilar izquierdo prominente, con hilio graso conservado, mide de 11 mm en su eje axial menor (en estudio previo era de 9 mm). Reservorio de quimioterapia pectoral derecho con extremo distal del catéter en vena cava superior. No se observa lesiones óseas infiltrativas en el esqueleto torácico.
Impresión: Leve aumento de tamaño de una pequeña adenopatía axilar izquierda. El resto del examen sin hallazgos patológicos.